Informe de TC de tórax

Hallazgos:
Árbol traqueo-bronquial principal permeable. Discreto engrosamiento las paredes bronquiales en los lóbulos superiores. No se observa imágenes de condensación. Pequeños nódulos pulmonares de 4 mm en el segmento lateral del lóbulo medio y basal anteromedial del lóbulo inferior izquierdo (imágenes 189, 205 y 242). No se observa nódulos de carácter sospechoso. No se observa derrame pleural. Corazón de tamaño normal. Grandes vasos mediastínicos de trayecto y calibre normales. No se observa linfonodos mediastínicos aumentados de tamaño. Esqueleto torácico sin lesiones traumáticas ni destructivas.

Impresión:
Sin hallazgos de significado patológico específico.